Informe de TC de tórax

Hallazgos:
Artefacto de movimiento y respiración de la paciente Tráquea y bronquios principales permeables, de calibre normal. Focos de condensación periféricos en segmento lateral del lóbulo medio y en ambos lóbulos inferiores. Adenopatías paratraqueales derechas, de hasta 20 mm. Algunos pequeños nódulos en vidrio esmerilado peribronquiales de ubicación periférica en el lóbulo superior izquierdo, a modo de ejemplo (imagen 160). Engrosamiento de las paredes de los bronquios segmentarios de predominio de los lobulos inferiores Corazón de tamaño aumentado. Sin derrame pericárdico. Grandes vasos mediastínicos de trayecto y calibre normal. Placas parietales calcificadas en aorta, vasos supraaórticos y coronarias. Esqueleto torácico sin lesiones infiltrativas ni traumáticas evidentes. Cifosis dorsal y espondilosis de columna vertebral.

Impresión:
Focos de condensación basales bilaterales. Hallazgos considerados atípicos para neumopatía Covid 19. Adenopatías mediastínicas. Ateromatosis aortocoronaria y vasos supraaórticos. Cardiomegalia.